Hallazgos:
Árbol tráqueo-bronquial principal permeable. Grandes vasos mediastínicos de trayecto y calibre normal. Placas calcificadas en las paredes aorticas. Pulmones bien insuflados Pequeño nódulo de 3mm en el lóbulo superior izquierdo, segmento lingular superior, de aspecto inespecífico. Adherencia pleurofrenica basal y anterior derecha. No se observa linfonodos mediastínicos aumentados de tamaño. Corazón de tamaño normal. Calcificaciones en arterias coronarias.

Impresión:
Pequeño nódulo pulmonar de naturaleza indeterminada. Ateromatosis calcica aortica y coronaria.